Hallazgos:
Aorta torácica permeable, sin flap de disección, hematoma intramural ni cambios inflamatorios. Presenta placas ateromatosas parcialmente calcificadas, en la aorta descendente varias hipodensas de superficie irregular. Presenta dilataciones en el arco distal y en la aorta descendente, el mayor calibre de esta última está a la altura de la desembocadura del seno coronario. Medidas de la aorta: Anillo valvular aórtico: 24 x 20 mm. Porción sinusal: 27 x 32 x 29 mm. Unión sinotubular: 27 x 28 mm. Aorta ascendente proximal: 31 x 29 mm. Aorta ascendente distal: 30 x 29 mm. Arco aórtico transverso: 31 x 24 mm. Arco aórtico distal: 43 x 39 mm. Istmo: 31 x 29 mm. Aorta descendente: 39 x 34 mm Vasos supraaórticos permeables, con placas de ateromas hipodensas en el origen. El origen de las arterias coronarias es normal. El tronco de la arteria pulmonar mide 27 mm. Superficies pleurales y pericárdica sin alteraciones. Corazón con aumento de grosor de las paredes del VI. No se observa linfonodos mediastínicos ni hiliares aumentados de tamaño. Árbol traqueo-bronquial principal permeable, con escasas secreciones en la tráquea. No se observa focos de condensación ni nódulos pulmonares de carácter sospechoso. Moderado enfisema centrolobulillar. Bandas atelectásicas en inferiores, lóbulo medio y língula. Esqueleto torácico sin lesiones traumáticas ni destructivas evidentes. Pequeño nódulo hipodenso tiroideo derecho.

Impresión:
Aneurisma del arco aórtico distal y de la aorta descendente, según lo descrito. Ateromatosis aórtica, con placas de aspecto vulnerable en aorta descendente. Moderado enfisema pulmonar. Hipertrofia ventricular izquierda.